Informe de TC de tórax
Hallazgos: Árbol tráqueo-bronquial principal permeable. Grandes vasos mediastínicos de trayecto y calibre normal. Pulmones bien insuflados, pequeñas opacidades reticulares en segmentos basales posteriores de ambos lóbulos inferiores, inespecíficos. Líneas atelectásicas bibasales.. Sin imágenes de condensación ni nódulos. No se observa derrame pleural. No se observa linfonodos mediastínicos aumentados de tamaño. Corazón de tamaño normal. Cambios degenerativos en últimos cuerpos cervicales vertebrales.
Impresión: Examen sin hallazgos significativos.